TC de tórax
ANTECEDENTES CLINICOS: LES. Tabaquismo, disnea de origen pulmonar segundario a lupus, EPOC. Pulmones hipoinsuflados. No se observa enfisema. No se observa enfermedad sugerente de enfermedad intersticial. Opacidad nodular de 10 mm de diámetro en el segmento apico posterior del lóbulo superior izquierdo, con esbozo de broncograma aéreo. Árbol traqueo bronquial permeable. No se observa linfonodos mediastínicos aumentados de tamaño. Cámaras cardíacas de tamaño normal.
Impresión: Opacidad focal nodular del lóbulo superior izquierdo. Se sugiere control precoz ya que puede corresponder a un foco inflamatorio o a una lesión neoplásica.